Tomografía computada de tórax

Descripción de hallazgos:
Árbol traqueo-bronquial principal permeable con engrosamiento de las paredes bronquiales. Imagen aérea tubular paratraqueal inferior izquierda con comunicación filiforme al lumen del bronquio fuente izquierdo, compatible con un bronquio rudimentario. Nódulo sólido de 6 mm en la língula. No se observa focos de condensación. Superficies pleurales y pericardio sin alteraciones. Derrame pleural laminar izquierdo. Aumento de tamaño de la aurícula izquierda. Calcificación del anillo de la válvula mitral y ateromatosis coronaria. Leve derrame pericárdico. Grandes vasos mediastínicos de trayecto y calibre normales. Extensa ateromatosis aórtica con placas complejas. Linfonodo retrocrural derecho de 6 mm. Esqueleto torácico sin lesiones traumáticas ni infiltrativas evidentes. Espondilosis dorsal. Aumento de volumen del lóbulo tiroideo derecho a expensas de dos nódulos de 16 y 28 mm en sus ejes principales, heterogéneos con centro hipodenso.

Impresión:
Nódulo pulmonar izquierdo, de naturaleza indeterminada. Nódulos tiroideos derechos. Se sugiere estudio dirigido. Leve derrame pericárdico y mínimo derrame pleural izquierdo. Cardiomegalia. Ateromatosis aortocoronaria.